DESCRIPCIÓN DE HALLAZGOS:
Árbol tráqueo bronquial principal permeable. Compromiso difuso de predominio subpleural difuso caracterizado por retículo asociado a algunas áreas en vidrio esmerilado en estas mismas zonas y bronquiectasias por tracción hacia segmentos medios y basales. Discreto enfisema centrolobulillar. No se observan imágenes sugerentes de condensación ni nódulos sospechosos. No existe una distribución ápico basal evidente del retículo. Grandes vasos de trayecto y calibre conservado. Arco aórtico y aorta descendente con calcificaciones parietales. Arterias coronarias calcificadas. Corazón de tamaño normal. Pericardio sin alteraciones. Cambios degenerativos de la columna dorsal. No se observan imágenes óseas traumáticas ni destructivas. Pequeña hernia hiatal por deslizamiento.

IMPRESIÓN DIAGNÓSTICA:
Enfermedad pulmonar intersticial fibrosa con patrón de posible UIP. Ateromatosis aorto-coronaria.